Informe de TC de tórax

Hallazgos:
Árbol traqueo-bronquial principal permeable. No se observan signos de condensación. Persisten sin cambios los nódulos pulmonares bilaterales, destacando un nódulo de 6 mm en el segmento medial del lóbulo medio (imagen 178), nódulo adosado a vaso de 4 mm en el segmento lateral del lóbulo medio (imagen 188), de 7 mm en el segmento basal posterior del lóbulo inferior derecho (imagen 228) y de 6 mm en el segmento basal lateral del mismo lóbulo (imagen 195). El resto de los nódulos adosados a vasos o a pleura no presentan variaciones. No han aparecido nuevos nódulos. Foco periférico de atenuación en vidrio esmerilado en el segmento medial del lóbulo medio. No se observa derrame pleural. Líquido pericárdico laminar. Corazón de tamaño normal. No se observan linfonodos mediastínicos aumentados de tamaño. Grandes vasos mediastínicos de trayecto y calibre normales, permeables. No se observan lesiones óseas traumáticas ni destructivas.

Impresión diagnóstica:
Nódulos pulmonares sin cambios respecto a examen previo. Foco de atenuación periférico en vidrio esmerilado en el segmento medial del lóbulo medio, que puede estar en el contexto de patología inflamatoria-infecciosa.